Informe de TC de tórax

Hallazgos:
Artefacto por movimiento respiratorio. Tráquea y bronquios principales permeables. Leve disminución de densidad de las áreas en vidrio esmerilado bilaterales, de distribución peribroncovascular y periféricas, aunque de similar extensión. No se observa panalización. Leve engrosamiento septal liso bilateral de predominio superior. No se observa imágenes de condensación ni nódulos sospechosos. Pulmones hipoinsuflados con elevación del diafragma derecho y atelectasias segmentarias basales y del segmento superior del lóbulo inferior derecho. Atelectasia completa del lóbulo medio. Enfisema centrolobulillar y paraseptal aislado. Leve derrame pleural izquierdo y mínimo derrame pleural derecho. Corazón de tamaño normal. Ateromatosis calcificada coronaria. Grandes vasos mediastínicos de trayecto y calibre normal. Ateromatosis calcificada de aorta y vasos supra-aórticos. No se observa linfonodos hiliares ni mediastínicos mayores de 10 mm. No se observan lesiones óseas traumáticas ni destructivas. Catéter venoso central izquierdo con extremo distal en tronco venoso braquiocefálico izquierdo.

Impresión:
Signos de enfermedad pulmonar difusa con predominio de vidrio esmerilado, inconsistente con UIP, posiblemente corresponda a NSIP con áreas de neumonía organizada, en contexto de patología de base. Algunos elementos de edema intersticial sobreagregados. Atelectasia del lóbulo medio. Leve derrame pleural izquierdo y mínimo derrame pleural derecho. Ateromatosis coronaria y aórtica.